INFORME DE TC DE TÓRAX

DESCRIPCIÓN DE HALLAZGOS:
Traqueostomía y vía aérea principal permeables. Se han retirado los drenajes pleurales. Moderado derrame pleural bilateral, mayor a derecha, donde se observan algunos contornos convexos en las regiones dependientes, sugerentes de loculación. También se aprecia componente intracisural del derrame derecho. El derrame pleural izquierdo presenta algunas burbujas aéreas en su espesor, que han disminuido comparativamente con estudio de agosto de 2019, a correlacionar con antecedentes de retiro de pleurostomía. Atelectasias pasivas bilaterales y un engrosamiento liso septal asociado. Grandes vasos mediastínicos sin cambios. Placas ateromatosas calcificadas en aorta y vasos supraaórticos. Aparentemente las adenopatías mediastínicas persisten sin cambios en este estudio no contrastado. Cardiomegalia global. Calcificaciones coronarias. No ha aparecido derrame pericárdico. Alambres de esternotomía continuos. Cambios postquirúrgicos de revascularización miocárdica y electrodos de monitorización epicárdicos. Marcapasos en región pectoral izquierda, con extremos de los electrodos sin cambios. Catéteres derechos subclavio y de hemodiálisis , con extremos distales en aurícula derecha. Resto sin cambios.

IMPRESIÓN:
Moderado derrame pleural bilateral, mayor a derecha, donde presenta signos sugerentes de loculación y componente intracisural. El resto del estudio sin nuevos hallazgos significativos que consignar.